TOMOGRAFÍA COMPUTADA DE TÓRAX
DESCRIPCIÓN DE HALLAZGOS: Adecuada opacificación de arterias pulmonares y de sus ramas principales, no identificando defectos de llene sugerentes de tromboembolismo. Corazón de tamaño normal, con relación del VD/ VI menor de 1. Calcificaciones en vasos coronarios. Tronco de la arteria pulmonar de calibre normal, mide 26 mm. Pericardio fino, sin derrame. No se observa derrame pleural. Dilatación del sistema ácigos y hemiácigos, y de venas superficiales ramas de las epigástricas. Vía aérea central principal permeable. No se observan focos de condensación ni nódulos pulmonares sospechosos. Pequeño nódulo poligonal subpleural de 3 mm en segmento lateral del lóbulo medio, con aspecto de linfonodo intrapulmonar. Linfonodos paraesofágicos en relación al ligamento pulmonar, de hasta 7 mm. No identifico otras adenopatías mediastínicas. Esqueleto torácico sin lesiones agresivas evidentes.
IMPRESIÓN: Estudio sin evidencia de trombo embolismo pulmonar. Ateromatosis coronaria. Pequeñas adenopatías paraesofágicas, inespecíficas.